INFORME DE TC DE TÓRAX
ANTECEDENTES CLÍNICOS: Fibrosis pulmonar. Dolor torácico.
DESCRIPCIÓN DE HALLAZGOS: Signos de enfermedad pulmonar intersticial con patrón de neumonía intersticial usual, con extensa panalización y bronquiectasias por tracción, levemente asimétrico, mayor en el hemitórax derecho. Extensa áreas de ocupación del espacio aéreo en el lóbulo inferior del derecho que compromete los segmentos basal posterior y superior. Esta última morfología nodular, de 4,1 cm de diámetro. Masa de aspecto neoplásico en la región superior derecha con extenso compromiso de la pared torácica, que mide 4,3 x 3,9 cm. Esta lesión compromete el segundo arco costal y posiblemente la musculatura de la pared. Adenopatías hiliares derechas, y mediastínicas ipsi y contralaterales, de hasta 16 mm de diámetro. Grandes vasos de trayecto y calibre normal. Corazón de tamaño normal. No se observan adenopatías en la regiones supraclaviculares. Hígado disminuido de densidad y de estructura heterogénea en el lóbulo derecho. Quiste hepáticos.
IMPRESIÓN: Fibrosis pulmonar con patrón de neumonía intersticial usual. Extensas áreas de ocupación del espacio aéreo en el lóbulo inferior derecho sospechoso de un compromiso neoplásico. Adenopatías hiliares y mediastínicas. Masa de pared torácica derecha con compromiso costal que debe corresponder a una lesión secundaria. Hígado heterogéneo, parcialmente caracterizado con este estudio.